TC de tórax

Hallazgos:
Análisis de arterias coronarias: El nacimiento de las arterias coronarias es normal. La dominancia es derecha. La medición del calcio coronario es de 89,6 UA. Lo que corresponde calcificación leve. - Coronaria derecha: No se observan placas de ateroma calcificadas. - Tronco izquierdo: Se observa una placas calcificas. - Descendente anterior: Se identifica al menos dos placas de ateroma calcifica. - Circunfleja: se observan al menos tres placas de ateroma calcificadas. Se observa calcificación leve de la pared de la aorta torácica en el arco y segmento descendente. El tronco de la arteria pulmonar mide 21 mm. Parénquima pulmonar visible sin alteraciones. Como hallazgo incidental se aprecia engrosamiento con densidad tejido adiposo del septo interauricular.

Impresión diagnóstica:
Índice de Agatson de 89,6 UA, percentil 90 de score MESA. Hiperplasia lipomatosa del septo interauricular.